ANTECEDENTES CLÍNICOS: Linfoma cervical. Neumonía aspirativa.
HALLAZGOS: Cánula de traqueostomía bien situado. Ascenso del hemidiafragma derecho Condensación y vidrio esmerilado que ocupa principalmente el segmento posterior del lóbulo superior derecho y algunas opacidades peribronquiales escasas en el lóbulo inferior. Derrame pleural derecho leve sin signos de tabicación, con condensación y atelectasia pasiva adyacente. Escasas opacidades atelectásicas basales izquierdas. Aorta torácica de calibre conservado. Placas de calcio la pared aórtica y arterias coronarias. Defectos de llene lineales en arteria para el lóbulo superior derecho que se extiende al segmento posterior, y arteria interlobar que se extiende al segmento basal lateral, similar al estudio anterior. La arteria pulmonar mide 32 mm. Corazón de tamaño normal. No se observan adenopatías hiliares o mediastínicas. En la región cervical se observa un proceso expansivo que compromete principalmente la región media e izquierda, con invasión de los planos faringotraqueales. Trombosis con ocupación parcial del lumen de venas yugulares internas. No se observan lesiones óseas destructivas.
IMPRESIÓN: Extenso foco de condensación en el lóbulo superior derecho con aspecto de un foco infeccioso. Leve derrame pleural derecho con atelectasia adyacente. Tromboembolismo pulmonar. Trombosis de venas yugulares internas.